DESCRIPCIÓN DE HALLAZGOS:
Vía aérea principal permeable, con algunas secreciones en el lumen de la tráquea y bronquio fuente izquierdo. No se observa focos de condensación. Pequeños nódulos cisurales derechos, con aspecto a linfonodos intrapulmonares, sin cambios. Tampoco presenta variaciones el nódulo de 2 mm de la língula (imagen 191); no se observa nódulos mayores a 5 mm. Superficie pleural lisa, sin derrame. Grandes vasos mediastínicos permeables calibre normal. Placas de ateroma parcialmente calcificadas aórticas y en el origen de la arteria subclavia izquierda. Corazón de tamaño normal, no se observa derrame pericárdico. No se identifica adenopatías. Reservorio en hemitórax anterior derecho, con extremo distal del catéter insinuado en aurícula derecha. Esqueleto torácico sin lesiones de tipo agresivo.

IMPRESIÓN:
Examen sin cambios significativos.